TOMOGRAFÍA COMPUTADA DE TÓRAX

HALLAZGOS:
Árbol tráqueo bronquial principal permeable. Bronquiectasias en lóbulo medio y língula con signos de impactación mucosa. Bandas parenquimatosas densas en ambos ápices pulmonares y lóbulo medio de aspecto cicatricial. Los nódulos pulmonares descritos en examen previo se mantiene de igual número y tamaño, a modo de ejemplo el mayor en el lóbulo superior derecho de 5 mm (imagen 67). Enfisema centrolobulillar y paraseptal sin cambios. Superficies pleurales y pericardio sin alteraciones. No se identifican linfonodos mediastínicos aumentados de tamaño. Corazón de tamaño normal. Grandes vasos mediastínicos de calibre y trayecto habituales. Ateromatosis aórtica marginal. Aneurisma sacular del cayado aórtico de 8 mm, sin cambios. Esqueleto torácico sin lesiones infiltrativas. Reservorio de quimioterapia pectoral derecho con extremo distal de catéter en vena cava superior. Nódulo tiroideo derecho de 10 mm, sin cambios respecto a examen de 12/08/2016.

IMPRESIÓN DIAGNÓSTICA:
Nódulos pulmonares bilaterales sin cambios respecto a estudios previos. Enfisema pulmonar leve. Aneurisma sacular del cayado aórtico sin cambios respecto a estudio previo.